Tomografía computada de tórax

Hallazgos:
En el territorio vascular pulmonar no se observan defectos de llene que sugieran trombos. El tronco de la arteria pulmonar aumentada de calibre, mide 33 mm. Corazón de tamaño normal, sin signos sobrecarga derecha. No se observan trombos intracavitarios. Aorta de trayecto y calibre conservado. Placas de calcio en la pared aórtica. Linfonodos hiliares y mediastínicos de tamaño normal. Esófago de grosor conservado. Ocupación bronquial por secreciones. Engrosamiento de paredes bronquiales. Atelectasia del lóbulo medio, el lóbulo inferior izquierdo y parcial del lóbulo inferior derecho. Algunas opacidades nodulares en vidrio esmerilado peribronquiales en el pulmón derecho. Pleura normal. Estructura ósea sin lesiones. Pared torácica sin hallazgos.

Impresión:
Examen sin evidencia de tromboembolismo pulmonar o sobrecarga derecha. Atelectasia del lóbulo medio y los lóbulos inferiores. Escasas opacidades vidrio esmerilado peribronquiales de aspecto inflamatorio. Aumento de calibre de la arteria pulmonar.